INFORME DE TC DE TÓRAX
HALLAZGOS: Examen técnicamente adecuado, con buena opacificación de la arteria pulmonar y sus ramas. No se observan defectos de llene en el árbol arterial pulmonar compatibles con trombos. Tronco de la arteria pulmonar de 22 mm de diámetro. Cámaras cardiacas de tamaño conservado, con relación VD/VI menor a 1. Placas de ateroma calcificadas en arterias coronarias. Marcapasos en la región pectoral izquierda con extremo distal de los electrodos en aurícula y ventrículo derechos. Grandes vasos mediastínicos de calibre conservados. Múltiples placas de ateroma, algunas calcificadas en arco aórtico, vasos supraaórticos y aorta descendente. No se observan linfonodos mediastínicos, hiliares ni axilares aumentados de tamaño. No se observa derrame pleural ni pericárdico. Árbol traqueo-bronquial principal permeable. Extensas opacidades en vidrio esmerilado, bilaterales, que compromete todo los lóbulos pulmonares, algunas de predominio periféricas, asociado a algunos pequeñas focos condensación, mayor en base derecha. En el esqueleto torácico no se identifican lesiones óseas destructivas. Cambios degenerativos dorsales. De forma incidental, en segmentos visibles del abdomen se observan signos de daño hepático crónico inicial caracterizado por contornos nodulares y cisuras amplias. Imagen de aspecto quística renal izquierda de 69 mm, de similar tamaño que en estudios previos.
IMPRESIÓN DIAGNÓSTICA: Examen sin evidencias de tromboembolismo pulmonar. Neumopatía multifocal, con hallazgos altamente sospechosos de neumonía por COVID 19. Ateromatosis coronaria, de vasos supraaórticos y de aorta. Signos de daño hepático crónico inicial.